Hallazgos:
Árbol tráqueo-bronquial principal permeable. Grandes vasos mediastínicos de trayecto y calibre normal. Tronco de arteria pulmonar mide 25mm. Pulmones bien insuflados, sin imágenes de condensación. Micronodulos en ambos campos, de distribución difusa, también presentes adosados a las cisuras. Nódulo plano en vidrio esmerilado, de 6mm, en el segmento anterior del LSD. Nódulo calcificado de 3mm en del segmento basal anterior del LII. No se observa derrame pleural. No se observa adenopatías mediastínicas. Corazón de tamaño normal. Calcificaciones parietales del arco aórtico.

Impresión:
Compromiso micronodular pulmonar, por su distribución podría corresponder a Sarcoidosis. Nódulo en vidrio esmerilado en el segmento anterior del LSD, se sugiere controlar con TC en tres o seis meses.